Informe de TC de tórax

Hallazgos:
Árbol traqueo-bronquial principal permeable. No se observa focos de condensación. Nódulo en vidrio esmerilado de 5 mm en el segmento posterior del lóbulo superior derecho (imagen 150), sin variaciones significativas con respecto a estudios previos. Dos nódulos paracisurales en el segmento superior del lóbulo inferior derecho (imágenes 183 y 187), también sin cambios. No han aparecido nuevos nódulos. Superficies pleurales y pericárdica sin alteraciones. Corazón de tamaño normal. Calcificaciones coronarias. Grandes vasos mediastínicos de calibre y trayecto normales. No se observa linfonodos mediastínicos aumentado de tamaño. Esqueleto torácico sin lesiones traumáticas ni infiltrativas evidentes, con cambios degenerativos. Nódulos tiroideos hipodensos a derecha de hasta 5 mm. El lóbulo tiroideo derecho es de mayor tamaño, con extensión hacia el aspecto más cefálico del mediastino superior. Reservorio de quimioterapia en la región pectoral derecha y catéter con extremo distal en vena cava superior.

Impresión diagnóstica:
Nódulo pulmonar en vidrio esmerilado en el LSD, sin cambios. Ateromatosis coronaria. Bocio nodular.